TC DE TÓRAX

HALLAZGOS:
Árbol traqueo-bronquial principal permeables Adherencia pleuro-pulmonar del seno costofrénico derecho, sin cambios. No se observa focos de condensación ni nódulos pulmonares. No se observa derrame pleural ni pericárdico. Corazón de tamaño normal. Grandes vasos mediastínicos de trayecto y calibre conservados. No se observa linfonodos mediastínicos aumentados de tamaño. Pequeña imagen lítica de borde esclerótico en el 9° arco costal posterior izquierdo, sin cambios respecto a examen previo Esqueleto torácico sin lesiones traumáticas ni infiltrativas.

IMPRESIÓN:
Examen sin evidencia de diseminación torácica secundaria